TOMOGRAFÍA COMPUTADA DE TÓRAX

HALLAZGOS:
Vía aérea principal permeable, de paredes levemente engrosadas. Atelectasias subsegmentarias bibasales y lingular inferior. No se observa imágenes de condensación ni nódulos sospechosos. Pequeña opacidad en vidrio esmerilado en el lóbulo superior izquierdo, subpleural inespecífica, posiblemente inflamatoria. Escasas opacidades nodulares centrolobulillares en el LI, compatible con leves cambios inflamatorios de la vía aérea distal. Tiroides aumentada de tamaño, con un nódulo calcificado en su lóbulo derecho. Superficies pleurales y pericardio sin alteraciones. No se observa derrame pleural. Corazón de tamaño normal. Calcificaciones coronarias. Aorta y arteria pulmonar de calibre normal (el tronco de la arteria pulmonar mide 30 mm). Placas parietales calcificadas en aorta y vasos supra-aórticos. No se observa adenopatías mediastínicas. Esqueleto torácico sin lesiones traumáticas ni infiltrativas evidentes. Marcapasos en región pectoral izquierda con electrodos en aurícula y ventrículo derechos.

IMPRESIÓN:
Signos inflamatorios bronquiales y leve bronquiolitis infecciosa. Atelectasias subsegmentarias bibasales y lingular inferior. Ateromatosis aorto-coronaria y de vasos supraaórticos. Bocio difuso.